Informe de TC de tórax

Hallazgos:
Árbol traqueo-bronquial principal permeable. Pulmones poco insuflados. No se observan imágenes de condensación. Extenso enfisema pulmonar de predominio centro acinar que compromete las regiones superiores de ambos pulmones, ya presente estudio previo, actualmente de mayor extensión. Atelectasias subsegmentarias bibasales mayores a izquierda. Superficies pleurales y pericardio sin alteraciones. Corazón de tamaño normal. Grandes vasos mediastínicos de trayecto y calibre normales. Dilatación de la aorta ascendente de hasta 42 mm de diámetro. Moderada ateromatosis cálcica de la aorta torácica, vasos supraaórticos y coronarios. No se observan linfonodos mediastínicos aumentados de tamaño. Esqueleto torácico sin lesiones.

Impresión:
Enfisema centro acinar. Atelectasias subsegmentarias bibasales mayores a izquierda. Dilatación de la aorta ascendente. Ateromatosis cálcica de la aorta torácica, vasos supraaórticos y coronarios.